Tomografía computada de tórax

Descripción de hallazgos:
Tráquea y bronquios principales permeables. Leve engrosamiento bronquial. Escasas secreciones traqueales. No se identifican imágenes de condensación pulmonar ni nódulos sospechosos. Grandes vasos mediastínicos de calibre y trayecto conservados. Como variante anatómica la arteria vertebral izquierda nace del arco aórtico. Mínima cantidad de placas calcificadas en aorta. Superficies pleurales y pericardio sin alteraciones. Corazón de tamaño normal. No se identifican linfonodos mediastínicos ni axilares mayores de 10 mm. Pequeño linfonodo epipericárdico derecho de 3 mm, inespecífico. Esqueleto torácico sin lesiones de aspecto destructivo ni infiltrativo evidentes. En segmentos visualizados del abdomen se identifican dos pequeñas lesiones focales hepáticas hipodensas de 10 y 17 mm, con densidad líquida, que pueden corresponder a quistes.

Impresión diagnóstica:
Mínima ateromatosis aórtica. Resto del estudio sin hallazgos patológicos significativos.